TC DE TÓRAX
HALLAZGOS: Árbol traqueo-bronquial principal permeable. No se observa focos de condensación ni nódulos sospechosos. No se observa derrame pleural. Superficie pleural y pericárdica sin alteraciones. Corazón de tamaño normal. Placas de ateroma calcificadas en ambas arterias coronarias y en los velos de la válvula aórtica. Grandes vasos mediastínicos del trayecto y calibre conservados, algunas placas calcificadas aórticas. No se observan adenopatías mediastínicas. No se observan lesiones óseas destructivas. Cambios degenerativos dorsales.
IMPRESIÓN: Ateromatosis aórtica y coronaria.